TC DE TÓRAX
HALLAZGOS: Tráquea y bronquios permeables, de calibre conservado. Parénquima pulmonar de estructura normal, sin nódulos ni focos de condensación. Pequeño quiste enfisematoso en el lóbulo inferior derecho. No se observa derrame pleural. Grandes vasos de trayecto y calibre conservado. Corazón de tamaño normal. Leve derrame pericárdico. No se observa signos de trombo embolismo en este control. Linfonodos hiliares y mediastínicos normales. No se observan adenopatías axilares o en las regiones inferiores del cuello. Han regresado las masas de partes blandas que se observaban en la pared torácica en el estudio anterior.
IMPRESIÓN: Regresión de las masas de partes blandas de pared torácica. Leve derrame pericárdico.